Tomografía computada de tórax

Hallazgos:
Examen técnicamente adecuado, con buena opacificación de la arteria pulmonar y sus ramas. Masa hiliar derecha de bordes mal definidos, con medidas aproximadas de 37 x 41 x 62 mm en sus ejes transverso, antero posterior y craneocaudal respectivamente, que colapsa casi por completo los bronquios para el LSD y para el lóbulo medio. Al mismo tiempo envuelve y disminuye de calibre a todas las ramas principales de la arteria pulmonar derecha y a la vena pulmonar superior de este lado, las que sin embargo presentan flujo hacia distal. Bajo estas condiciones no se observan defectos de llene en el árbol arterial pulmonar compatibles con trombos. Tronco de la arteria pulmonar de calibre aumentado, mide 31 mm de diámetro. Cardiomegalia. Cámaras cardiacas de tamaño conservado, con relación VD/VI < 1. Restantes vasos mediastínicos sin alteraciones. Placas de ateroma no calcificadas en arco aórtico. Múltiples adenopatías mediastínicas para aorticas, ventana aorto pulmonar, para traqueales inferiores derechas y las mayores a nivel cervical bajo, la mayor a derecha de 23 mm. Leve derrame pleural derecho. Tráquea y bronquios principales a izquierda permeables. Pulmones adecuadamente insuflados, sin imágenes de condensación. Múltiples nódulos pulmonares bilaterales de hasta 5 mm. Leve engrosamiento del intersticio axial y periférico de lóbulo medio y superior derecho. Esqueleto torácico sin lesiones traumáticas ni infiltrativas evidentes actuales. Fracturas costales antiguas inferiores derechas.

Impresión:
Examen sin evidencias tromboembolismo pulmonar. Masa hiliar derecha de aspecto neoplásico asociado a adenopatías mediastínicas y cervicales bajas. Múltiples nódulos pulmonares de naturaleza indeterminada. Engrosamiento del intersticio pulmonar derecho y leve derrame pleural derecho, lo que puede traducir linfangitis carcinomatosa. Dilatación del tronco de la arteria pulmonar que puede traducir hipertensión pulmonar. Cardiomegalia.